TC de tórax

Hallazgos:
Árbol tráqueo-bronquial principal permeable. Grandes vasos mediastínicos de trayecto y calibre normales. Calcificaciones parietales aórticas. Pulmones sin imágenes de condensación. Pequeños nódulos pulmonares sólidos bilaterales de hasta 4 mm en los segmentos anterior del LSD, basal anterior del LID y apicoposterior del LSI y lingular superior, aparentemente sin variaciones significativas. Banda atelectásica subsegmentaria anteromedial del LLI y lóbulo medio. No se observa derrame pleural. No se observa linfonodos mediastínicos aumentados de tamaño. Corazón de tamaño normal. Calcificaciones coronarias. Dos nódulos tiorideos uno de 4 mm en el lóbulo tiroideo izquierdo y otro en el lóbulo derecho, que mide 23 mm, heterogéneo, con calcificaciones. Acuñamiento de cuerpo vertebral T7. Imágenes focales hipodensas hepáticas y esplénicas menores de 5 mm. Colelitiasis. Pequeños quistes renales derechos.

Impresión diagnóstica:
Nódulos pulmonares bilaterales de aspecto indeterminado. Nódulos tiroideos bilaterales. Fractura de T7. Ateromatosis aortocoronaria. Colelitiasis.